Hallazgos:
Árbol tráqueo-bronquial principal permeable. Glándula tiroides aumentada de tamaño, el lóbulo izquierdo se encuentra intra torácico y presenta un nódulo sólido bien delimitado de 25mm de diámetro mayor. A nivel del arco aórtico, distal a la emergencia de la subclavia izquierda se aprecia un aneurisma sacular parcialmente trombosado que se posiciona hacia caudal en la ventana aortopulmonar. La aorta a este nivel mide 70 x 45 mm de diámetro. La boca del aneurisma mide 30 mm. La distancia entre el borde distal de la subclavia izquierda y el inicio del aneurisma es de 10 mm. Este aneurisma comprime parcialmente la arteria pulmonar izquierda. El tronco de la arteria pulmonar es de calibre normal, mide 29mm. No se observan linfonodos mediastínicos aumentados de tamaño. Pulmones bien insuflados, sin imágenes de condensación ni nódulos. Opacidad en vidrio esmerilado en el LSI adyacente al aneurisma. No se observa derrame pleural. Corazón de tamaño normal. Pequeña hernia hiatal por deslizamiento.

Impresión diagnóstica:
Aneurisma sacular del cayado aórtico parcialmente trombosado. Bocio nodular. Pequeña hernia hiatal.